Informe de TC de tórax
Hallazgos: Árbol traqueo bronquial principal permeable. Grandes vasos mediastínicos de trayecto y calibre conservados. Presencia de placas de ateromatosis cálcica en aorta descendente. El compromiso pulmonar de aspecto intersticial imaginológicamente no ha progresado, persiste el engrosamiento septal y del intersticio intralobulillar predominantemente subpleurales, asociado a presencias de algunas bronquiolectasias por tracción. No se observan áreas de panalización, hallazgos de cambios inflamatorios ni nódulos. Llama la atención que las arterias pulmonares en los lóbulos inferiores alcanzan la periferia pulmonar, lo que puede estar en el contexto de un síndrome hepato-pulmonar. No se ven imágenes de condensación. Nódulo calcificado de 5,8 mm ubicado en segmento basal lateral izquierdo. No se observan signos de neumotórax ni derrame pleural. Linfonodos mediastínicos de características normales. Corazón de tamaño normal.
Impresión: Los hallazgos descritos son compatibles con patrón no UIP, sin variación significativa con respecto a exámen previo. Ateromatósis cálcica de la aorta descendente.